INFORME DE TC DE TÓRAX

HALLAZGOS:
Árbol traqueo-bronquial principal permeable. Se mantiene nódulo en segmento apical de lóbulo superior derecho, de mismas características que en estudio anterior, midiendo 4 mm sin cambios en su densidad (imagen 92). No se observan focos de condensación ni otros nódulos sospechosos. Cambios cicatriciales en lóbulo inferior izquierdo, de aspecto postquirúrgico. No se observa derrame pleural. Leve cantidad de líquido pericárdico. Corazón de tamaño normal. Aorta de arteria pulmonar de calibre conservado. No se observan linfonodos mediastínicos aumentados de tamaño. Reservorio de quimioterapia en espesor de tejido celular subcutáneo de región pectoral izquierda, con extremo distal en vena cava superior. No se observan lesiones óseas traumáticas ni infiltrativas.

IMPRESIÓN:
Nódulo pulmonar derecho sin cambios respecto a examen anterior.